Tomografía computada de tórax
Hallazgos: Árbol traqueobronquial principal permeable. No se observa focos de condensación. Nódulo de 3 mm en el segmento anterior del lóbulo superior derecho. (Imagen 120). Otro nódulo de 2 mm en el mismo segmento, adyacente al hilio (imagen 142). Ambos nódulos presentes desde 2009 y sin variaciones en el estudio actual. No se observa nódulos de carácter sospechoso. Bandas atelectásicas en los segmentos basales posteriores de los lóbulos inferiores y en la língula. Superficies pleurales pericardio sin alteraciones. Corazón de tamaño normal. Vena yugular interna izquierda de menor diámetro en comparación con su homónimo contralateral. El resto de los grandes vasos mediastínicos de calibre y trayecto normales. Placas de ateromas calcificadas en la aorta, origen de vasos supra-aórticos y arterias coronarias. No se observa linfonodos mediastínicos aumentados de tamaño. Esqueleto torácico sin lesiones traumáticas ni infiltrativas evidentes. Costillas cervicales bilaterales, como variante anatómica.
Impresión: Examen sin evidencias de diseminación torácica de primario conocido. Ateromatosis aorto-coronaria.